TC de tórax

Descripción de hallazgos:
Examen técnicamente adecuado, con buena opacificación de la arteria pulmonar y sus ramas. Se identifica un defecto de llene central, compatible con trombo en las arterias para los segmentos medial del lóbulo medio, superior, basal anterior, basal lateral y basal posterior del LID y basal lateral y anteromedial del LII. Tronco de la arteria pulmonar de 33 mm de diámetro. Aumento de tamaño de la cámara cardiaca izquierda, con relación VD/VI > 1. Vena ácigos prominente. Resto de grandes vasos mediastínicos de calibre conservado. Ateromatosis aórtica calcificada del arco aórtico, aorta descendente y ramas supra-aórticas. No se observan linfonodos mediastínicos aumentados de tamaño. Engrosamiento pleuro-pulmonar apical derecho, inespecífico. Resto de superficies pleurales y pericardio sin alteraciones. Árbol traqueo-bronquial principal permeable. Pulmones adecuadamente insuflados, sin imágenes de condensación ni nódulos sospechosos. Esqueleto torácico sin lesiones traumáticas ni infiltrativas evidentes. Diminución de tórax del cuerpo vertebral L1. Incidentalmente se identifica lesión nodular de 4 UH en el lóbulo hepático izquierdo, compatible con quiste.

Impresión:
Signos de tromboembolismo pulmonar multisegmentario con signos de sobrecarga cardíaca derecha. Quiste hepático.